Hallazgos: Se identifican varios nódulos pulmonares (al menos 11), algunos calcificados y otros adosados a la superficie pleural. Los de mayor tamaño miden aproximadamente 8 mm. El árbol tráqueo bronquial se observa permeable. Las estructuras vasculares mediastínicas no presentan alteraciones salvo algunas placas calcificadas en las paredes aórticas. Cámaras cardíacas de tamaño normal. No se observa lesiones líticas en el esqueleto visible.
Impresión diagnóstica: Nódulos pulmonares bilaterales, algunos de naturaleza indeterminada y otros con características de benignidad (los calcificados y los adosados a la superficie pleural).